TC de tórax
Descripción de hallazgos: Tráquea, bronquio principales permeables, no observo lesiones endoluminales. Atelectasia subtotal con agrupamiento de estructuras broncovasculares, de aspecto cicatricial que compromete segmento posterior del lóbulo superior derecho. Incremento de la densidad del parénquima en “vidrio esmerilado” asociado a algunas opacidades reticulares finas y algunas bronquiolectasias por tracción, de distribución cortical, periférica y predominio en los lóbulos inferiores. No se observa enfisema. No hay nódulos pulmonares de aspecto sospechoso. En el mediastino la aorta torácica es de calibre normal, con calcificaciones del arco y segmento descendente, también hay calcificaciones de la arteria descendente anterior. El tronco de la arteria pulmonar se ve aumentado de calibre (35 mm.). Corazón de tamaño normal. No hay derrame pleural ni neumotórax. Los cortes incluyen abdomen muestran una disminución difusa del coeficiente de atenuación del hígado.
Impresión: Signos de hipertensión pulmonar. Ateromatosis aorto-coronaria. Alteración pulmonar intersticial inespecífica. Esteatosis hepática. Atelectasia cicatricial parcial del lóbulo superior derecho.